TC DE TÓRAX

HALLAZGOS:
Adecuado contraste de arteria pulmonar y ramas principales. No se observa defectos de llene sugerentes de trombos. Tronco de la arteria pulmonar de calibre conservado, mide 25 mm. Cámaras cardíacas de tamaño conservado, con una relación VD / VI menor de 1. Leve derrame pericárdico. Aorta torácica de calibre normal. Linfonodos mediastínicos de tamaño normal. Vía aérea principal permeable. Condensación y atelectasia de segmentos basales del lóbulo inferior derecho. Derrame pleural bilateral moderado derecha y leve a izquierda. Prótesis mamarias. Moderada cantidad de líquido peritoneal en los cortes visibles del abdomen. Esqueleto torácico sin lesiones destructivas.

IMPRESIÓN:
Sin evidencias de tromboembolía pulmonar. Derrame pleural bilateral y leve derrame pericárdico. Condensación y atelectasia en lóbulo inferior derecho. Moderada ascitis.